Informe de TC de tórax
Hallazgos: Árbol traqueo-bronquial principal permeable, con leve engrosamiento difuso de las paredes bronquiales. Pulmones sin imágenes de condensación ni nódulos sospechosos. Pequeño nódulo pulmonar poligonal de 4 mm en el segmento anterior del lóbulo superior izquierdo (imagen 150), con aspecto de linfonodo intrapulmonar. Leve engrosamiento septal liso de predominio en lóbulos superiores. Patrón de atenuación en mosaico bilateral, con algunas opacidades en vidrio esmerilado parcheadas de predominio inferior. Algunas opacidades reticulares periosteofíticas y en segmentos posteriores de los lóbulos inferiores. Superficies pleurales y pericárdica sin alteraciones. Corazón de tamaño normal. Grandes vasos mediastínicos de trayecto y calibre normales. En particular no se identifica imágenes de aneurismas, trombos ni flap de disección. El tronco de la arteria pulmonar mide 26 mm de diámetro. Orígenes de troncos supraaórticos, tronco celíaco, arteria mesentérica superior y arterias renales permeables y de calibre conservado. No se observa linfonodos mediastínicos aumentados de tamaño. Esqueleto torácico sin lesiones infiltrativas. Irregularidad y pequeño foco de esclerosis en el arco posterior de la quinta costilla derecha, adyacentes a la articulación costovertebral, sin un rasgo evidente de fractura. Fenómenos degenerativos vertebrales dorsales multisegmentarios. Esteatosis hepática.
Impresión: Angiotc de aorta torácica sin hallazgos significativos. Algunos signos de congestión pulmonar leve. Esteatosis hepática.